Tomografía computada de tórax

Hallazgos:
Discreta disminución de volumen y algunas densidades lineales irregulares en el lóbulo superior derecho posiblemente secuelas de neumonitis actínica. Nódulo sólido de 8 mm de diámetro en el segmento basal lateral del lóbulo inferior izquierdo. Nódulo sólido de 4 mm de diámetro en el segmento basal lateral del lóbulo inferior derecho. Numerosas lesiones líticas y algunas blásticas en cuerpos vertebrales, costillas y cabeza humeral izquierda. No se observan linfonodos mediastínicos aumentados de tamaño. Cámaras cardiacas de tamaño normal. No se observa derrame pleural.

Impresión:
Imágenes compatibles con metástasis óseas. Pequeños nódulos pulmonares que posiblemente corresponden también a implantes secundaros.